TC de tórax

Hallazgos:
Insuflación pulmonar adecuada. Nódulo pulmonar calcificado en el lóbulo superior izquierdo de 6 mm de diámetro. Las estructuras vasculares mediastínicas no presentan alteraciones. No se obsevan linfonodos mediastínicos aumentados de tamaño. Cámaras cardíacas de tamaño normal. Gran hernia hiatal.

Impresión:
Sin evidencias de diseminación intratorácica de su enfermedad de base.